Informe de TC de tórax
Descripción de hallazgos: Árbol tráqueo-bronquial principal permeable. Grandes vasos mediastínicos de trayecto y calibre normal. Pulmones bien insuflados, sin imágenes de condensación. Nódulo pulmonar sólido de 5 mm en el segmento basal lateral del lóbulo inferior izquierdo. No se observa derrame pleural. Linfonodo mediastinico paratraqual inferior derecho aumentado de tamaño (12mm) con hilio graso conservado. Corazón de tamaño normal. Calcificaciones parietales a nivel del arco aortico, y valvulas mitral y aortica.
Impresión diagnóstica: Pequeño nódulo pulmonar de naturaleza indeterminada. Sin evidencias de silicosis